TC de tórax

Descripción de hallazgos:
Tráquea y bronquios de calibre normal, permeables. Leve engrosamiento de las paredes bronquiales en forma difusa. Leve enfisema pulmonar paraseptal. Progresión de aéreas de vidrio esmerilado peribroncovascular bilaterales y aparición de focos de condensación nodulares, también peribroncovasculares, el mayor en el segmento posterior del lóbulo superior derecho, de 21 mm. Aparición de varios nódulos pulmonares de distribución aleatoria, de hasta 20 mm, de predominio en los lóbulos inferiores. Material de sutura en los lóbulos inferiores. No hay evidencias de derrame pleural. Corazón de tamaño normal. Calcificaciones en arterias coronarias. Arteria pulmonar de 27 mm. Aorta de calibre normal, con placas de ateroma calcificadas en las paredes. Linfonodos calcificados en mediastino e hilios pulmonares. No se han agregado adenopatías en mediastino. No se han agregado lesiones óseas destructivas.

Impresión diagnóstica:
Progresión del compromiso alveolar bilateral, pudiera ser de origen inflamatorio. Aparición de nódulos pulmonares bilaterales, de naturaleza indeterminada. Ateromatosis coronaria.